INFORME DE TC DE TÓRAX

HALLAZGOS:
Árbol traqueo-bronquial principal permeable. No se observa foco de condensación ni nódulos sospechosos. Bandas atelectásicas subsegmentaria basales derechas. No se observa derrame pleural. Corazón de tamaño normal. Superficie pericárdica sin alteraciones. Ateromatosis coronaria. A aumento del calibre del tronco de la arteria pulmonar, mide 31 mm. Aorta abdominal de calibre normal con algunas placas aórticas calcificadas. No se observan adenopatías mediastínicas ni axilares. Cambios degenerativos dorsolumbares. No se observan lesiones óseas destructivas en el esqueleto torácico.

IMPRESIÓN DIAGNÓSTICA:
Aumento del calibre del tronco de la arteria pulmonar que puede estar en el contexto de hipertensión pulmonar. Ateromatosis aórtica y coronaria.